Informe de TC de tórax

Hallazgos:
Tráquea y grandes bronquios permeables. Leve engrosamiento difuso de las paredes bronquiales de aspecto inflamatorio. No se demostró nódulos pulmonares sospechosos. Las superficies pleurales, y el pericardio no muestran alteraciones. No observo adenopatías hiliares o mediastínicas. Corazón levemente aumentado de tamaño. Ateromatosis de la aorta torácica. No se demostró lesiones óseas. El esófago torácico se observa levemente dilatado de forma difusa.

Impresión diagnóstica:
No se demostró evidencia de diseminación torácica. Ateromatosis aórtica. Leve dilatación esofágica.